Hallazgos:
Árbol traqueo - bronquial principal permeable. Discreta dilatación bronquial cilíndrica bibasal. No se observa focos de condensación. El nódulo sólido del segmento superior del lóbulo inferior derecho (imagen 130) sin variación significativa respecto estudio previo, mide 5 mm. Los otros pequeños nódulos derechos antes descritos impresionan corresponder a cruces vasculares. No han aparecido nuevos nódulos. Atelectasias subsegmentarias en el lóbulo medio y língula. No se observa derrame pleural. Corazón de tamaño normal. Superficie pericárdica sin alteraciones. Grandes vasos mediastínicos de trayecto y calibre conservados. Placas de ateroma no calcificadas en aorta descendente. No se observa adenopatías mediastínicas. Espondilosis dorsal. Lesión esclerótica en cuerpo vertebral de T10, de aspecto no agresivo. Pequeña hernia hiatal por deslizamiento, con contenido adiposo. Quiste renal izquierdo de aspecto simple. Vía biliar extrahepática dilatada, mide hasta 9 mm a nivel del colédoco, sin cambios. Pequeña lesión focal hepática hiperdensa de 4 mm en el segmento VI.

Impresión:
Pequeño nódulo del lóbulo inferior derecho, de naturaleza indeterminada, estable. Ateromatosis aórtica.